TC de tórax
Descripción de hallazgos: Árbol tráqueo-bronquial principal permeable. Grandes vasos mediastínicos de trayecto y calibre normal. Tronco de arteria pulmonar de calibre normal, mide 21mm. Pulmones bien insuflados, sin imágenes de condensación. Nódulo de 3 mm en el segmento anterior del LSD, sin cambios. Nódulo subpleural de 6 mm en el segmento superior del LID, sin cambios. Nódulo periférico de 5 mm en el segmento basal posterior del LID, sin cambios. No se observa derrame pleural. No se observa linfonodos mediastínicos aumentados de tamaño. Corazón de tamaño normal. Pericardio sin derrame. Catéter de quimioterapia con su reservorio en región pectoral izquierda y su extremo distal en vena cava superior.
Impresión: Nódulos pulmonares, presentes desde el 2007, sin cambios.